HALLAZGOS: Árbol traqueobronquial principal permeable. Tubo endotraqueal ubicado a 42 mm de la carina. Escasas secreciones alrededor del tubo. No se demuestran discontinuidad de la pared traqueal ni bronquial. Moderado hidroneumotorax derecho, de similar cuantía que en examen previo. Derrame pleural no tabicado a izquierda, de leve menor cuantía que en examen previo. Ha aumentado la extensión del enfisema de partes blandas descrito previamente, haciéndose evidente además en la región cervical bilateral, hemitórax izquierdo y dorso. Pequeño foco de relleno alveolar, vidrio esmerilado y árbol en brote en LII. Atelectasias bibasales, de menor cuantía a izquierda. Nódulos calcificados benignos de hasta 3 mm, sin cambios. Mínimo neumomediastino. Grandes vasos mediastínicos de calibre y trayecto normales, permeables. Corazón de tamaño normal. Pericardio sin alteraciones. No se observan Linfonodos mediastínicos aumentados de tamaño. Sonda enteral con extremo distal en estómago. Catéter venoso central con extremo distal insinuado en vena cava superior. Tiroides heterogenea sin cambios. Esqueleto toráxico sin evidencia de lesiones óseas traumáticas ni infiltrativas. Incidentalmente se observa ascitis y vesícula distendida hasta 118 mm., sin cambios con respecto a examen previo.
IMPRESIÓN DIAGNÓSTICA: Hidroneumotorax moderado derecho, sin cambios con respecto a examen previo. Aumento significativo del enfisema de partes blandas. Derrame pleural moderado izquierdo, de leve menor cuantía que en examen previo. Focos de condensación y vidrio esmerilado en LII, de aspecto inflamatorio-infeccioso. Atelectasias bibasales.